TC de tórax

Descripción de hallazgos:
Árbol traqueo-bronquial principal permeable. Pulmones adecuadamente insuflados. Cambios postactínicos en LSD sin cambios con estudio anterior. Nódulo en segmento lateral de lóbulo medio, sin cambios con estudio previo. No se observan nódulos en lóbulos inferiores, descritos en exámenes anteriores. Superficies pleurales sin alteraciones. Corazón de tamaño normal. Pericardio sin alteraciones. Grandes vasos mediastínicos de trayecto y calibre normales. Calcificaciones parietales aórticas. No se observan linfonodos mediastínicos aumentados de tamaño. Esqueleto torácico sin lesiones.

Impresión:
Nódulo pulmonar de lóbulo medio, sin cambios con examen previo. Cambios post actinicos en LSD sin cambios. Ateromatosis calcica aortica.